TC de tórax

Hallazgos:
Arbol traqueo bronquial permeable. Grandes vasos de trayecto y calibre normal. Algunas calcificaciones parietales de la aorta . Pulmones bien insuflados. Secuelas cicatriciales en los lóbulos superiores con disminución de volumen y bronquiectasias. Bronquiectasias en el lóbulo medio y la língula. Broqnuiectasias por tracción en los lóbulos inferiores. Opacidad nodular alargada de 13 x 7 mm en el lóbulo medio. Pequeño nodulo subpleural de 4 mm en el lóbulo inferior derecho. Dos nódulos de 3 mm en el lóbulo superior derecho. No observo derrame pleural Linfonodos mediastínicos de tamaño normal. Corazón de tamaño normal. Se observa cambios degenerativos a nivel de la columna dorsal. Cifosis dorsal severa. Pequeño nódulo tiroideo derecho de 6 mm.

Impresión:
Cambios cicatriciales en ambos lóbulos superiores. Bronquiectasias bilaterales con cambios fibrosos en las regiones basales. Opacidad nodular derecha de aspecto cicatricial. Pequeños nódulos pulmonares de naturaleza indeterminada. Ateromatosis cálcica de la aorta. Cifosis dorsal severa.